HALLAZGOS: Vía aérea central permeable. Pulmones poco insuflados, opacidad hipo ventilatoria basal posterior bilateral. Algunas imágenes de impactación mucosa bronquial en lóbulos inferiores. No observo foco de condensación ni opacidades pulmonares nodulares. Las superficies de la pleura y el pericardio no muestra alteraciones. Corazón y vasos mediastínicos de calibre y trayecto normal. Disminución de la densidad del pool sanguíneo vascular. Vía venosa yugular izquierda con extremo en vena cava superior. No observo lesiones óseas traumáticas, ni destructivas.
IMPRESIÓN: Sin hallazgos de significado patológico específico a nivel del parénquima pulmonar. Signos tomográficos de anemia importante.